TC de tórax

Descripción de hallazgos:
Vía aérea central permeable. Grandes vasos mediastínicos de trayecto conservado. No se observa linfonodos mediastínicos aumentados de tamaño. Leve aumento de tamaño de la aurícula derecha. Pulmones adecuadamente insuflados. No se observa focos de condensación. No se observa derrame pleural ni neumotórax. Pequeños nódulos tiroideos hipodensos bilaterales, de hasta 5 mm.

Impresión:
Leve dilatación de la aurícula izquierda. Pequeños nódulos tiroideos bilaterales.